Hallazgos: Árbol traqueo bronquial principal permeable. Engrosamiento pleural basal posterior izquierdo, asociado a leve derrame pleural , sin cambios. Persiste la opacidad pulmonar focal en el segmento posterior del lóbulo superior (imagen 61), sin cambios. Pequeños nódulos pulmonares en el segmento anterior del lóbulo superior derecho (imagen 54) y en el segmento anterior del lóbulo superior izquierdo (36), sin cambios. Corazón de tamaño normal. Grandes vasos mediastínicos de calibre y trayecto conservados Catéter venoso subclavio derecho con su extremo en la aurícula derecha. Pericardio fino. No se observan linfonodos mediastínicos aumentados de tamaño. Puente óseo entre sexto y séptimo arco costal posterior izquierdo.
Impresión: Engrosamiento residual asociado leve derrame pleural basal izquierdo, sin cambios. Pequeño nódulos y opacidades focales pulmonares bilaterales, sin cambios. Resto del examen sin variaciones significativas.